TC de tórax

Antecedentes:
Neoplasia de vejiga. Control. Se compara con tomografía de septiembre de 1018.

Hallazgos:
Tráquea y bronquios permeables. No se observan focos de condensación ni nódulos mayores de 4 mm. Superficies pleurales normales. Grandes vasos mediastínicos y corazón sin cambios. Linfonodos mediastínicos de tamaño normal. Vía venosa en vena cava superior. Estructura ósea estructura ósea sin lesiones destructivas o infiltrativas.

Impresión:
Examen sin hallazgos sugerentes de diseminación en el tórax.